Antecedente clínico: CA de recto operado. Control de quimioterapia. Elevado. Tráquea y bronquios permeables, de calibre conservado. En el persiste un nódulo de 8- 9 mm, sin cambios al comparar con estudio anterior (imagen 126). Nódulos cisurales izquierdos sin variaciones. Nódulo en LM mide 3 mm (im 90). El nódulo del segmento basal anterior derecho no presenta cambios, mide 5 mm (imagen 92). No aprecio otros nódulos. No se observan focos de condensación. Superficies pleurales normales. Grandes vasos mediastínicos y corazón sin cambios. No se observan adenopatías hiliares o mediastínicas. Linfonodo cervical izquierdo levemente aumentado de tamaño. No se observan lesiones óseas. Vía venosa la aurícula derecha.
Impresión diagnóstica: Nódulos pulmonares sin variaciones significativas al comparar con estudio anterior.